Hallazgos: Contraste adecuado de la arteria pulmonar hasta ramas segmentarias. No se identifican imágenes de trombo. Tronco de la arteria pulmonar de calibre normal. Cámaras cardíacas de tamaño normal. Leve dilatación de la aorta ascendente. Derrame pleural bilateral de leve cuantía. Condensación por fenómenos de atelectasia pasiva en ambos lóbulos inferiores. Ascenso de la cúpula frénica izquierda.
Impresión: Sin evidencia de tromboembolia pulmonar.